Tomografía computada de tórax
Descripción de hallazgos: Examen técnicamente adecuado, con buena opacificación de la arteria pulmonar y sus ramas. Se han resuelto la dilatación y los defectos de llene de ramas segmentarias y subsegmentarias para el lóbulo superior derecho, ambos lóbulos inferiores y la língula. Tronco de la arteria pulmonar de 29 mm de diámetro. Persiste la dilatación de la aurícula y ventrículo derechos, con normalización de la relación VD/VI < 1. Calcificaciones coronarias. Leve ateromatosis cálcica del arco aórtico. No se observan linfonodos mediastínicos aumentados de tamaño. Superficies pleurales y pericardio sin alteraciones. Árbol traqueo-bronquial principal permeable. Tenues opacidades en vidrio esmerilado subpleurales posteriores, que impresiona secundario a hipoventilación. Finas bandas atelectásicas bibasales. No se observan focos de condensación ni nódulos sospechosos. Tampoco se observan lesiones óseas de aspecto agresivo.
Impresión: Resolución del tromboembolismo pulmonar segmentario y subsegmentario bilateral. Persistencia de la dilatación atrio ventricular derecha. Resto sin cambios significativos.